TC DE TÓRAX
HALLAZGOS: Árbol tráqueo bronquial principal permeable. No se observan imágenes de condensación. Persiste en el lóbulo inferior izquierdo nódulo de 5 mm. (imagen 222), sin cambios. Nódulo de 3 mm. en el lóbulo superior derecho (imagen 89), presente en estudio previo, sin cambios. Nódulo de 3 mm. en el lóbulo superior (imagen 104), presente en estudio previo, sin cambios. No se observan otros nódulos en el parénquima pulmonar. No se observa derrame pleural. Corazón de tamaño normal. Pericardio sin alteraciones. Grandes vasos mediastínicos de trayecto y calibre conservado. No se observan linfonodos mediastínicos aumentados de tamaño. No se observan lesiones óseas traumáticas ni destructivas en el esqueleto torácico. Extensa calcificación del ligamento longitudinal anterior, compatible con DISH. Esteatosis hepática difusa. Nódulo de 9 mm. suprarrenal izquierdo, con densidad de tejido adiposo, sin cambios.
IMPRESIÓN: Control de nódulo pulmonar izquierdo, sin cambios respecto a estudio previo disponible de Mayo 2016.